Hallazgos:
Árbol tráqueo-bronquial principal permeable. Pulmones bien insuflados, no se observan imágenes de condensación ni nódulos sospechosos mayores a 4 mm. Superficies pleurales y pericardio sin alteraciones. Corazón de tamaño normal. Grandes vasos mediastínicos de trayecto y calibre normales. No se observan linfonodos mediastínicos aumentados de tamaño. Esqueleto torácico sin lesiones traumáticas ni infiltrativas evidentes.

Impresión diagnóstica:
Examen sin hallazgos de diseminación.